TC DE TÓRAX

HALLAZGOS:
Examen técnicamente adecuado, con buena opacificación de la arteria pulmonar y sus ramas. No se observa defectos de llene en el árbol arterial pulmonar compatibles con trombos. El tronco de la arteria pulmonar mide 26 mm de diámetro. Cámaras cardiacas de tamaño conservado, con relación VD/VI < 1. Adenopatía hiliar izquierda de 13 mm. Superficies pleurales y pericardio sin alteraciones. Árbol traqueo-bronquial principal permeable. Múltiples focos de condensación, algunos de ellos de morfología redondeada, de distribución periférica y peribroncovascular, con mayor compromiso de lóbulos inferiores, sin dilatación bronquial ni distorsión de arquitectura pulmonar.. Esqueleto torácico sin lesiones de aspecto agresivo.

IMPRESIÓN:
Examen sin evidencia de tromboembolismo pulmonar. Hallazgos altamente sugerentes de neumonía COVID 19. Adenopatía hiliar izquierda.